INFORME DE TC DE TÓRAX
HALLAZGOS: Árbol tráqueo-bronquial principal permeable, con algunas secreciones en el lumen de la tráquea y bronquio fuente derecho. Tubo endotraqueal con extremo distal a 38 mm de la carina. Enfisema paraseptal y centrolobulillar de predominio en el lóbulos superiores. Nódulo de 7 mm en segmento lateral del lóbulo medio. Nódulo pulmonar calcificado de 3 mm en segmento apical del lóbulo superior derecho, benigno. Derrame pleural bilateral de moderada cuantía, de densidad líquida, asociado a atelectasia parcial de los lóbulos inferiores. Corazón de tamaño normal. Grandes vasos mediastínicos de trayecto y calibre conservados. Ateromatosis cálcica aórtica. Catéter venoso yugular derecho con extremo en tronco venoso braquiocefálico derecho y catéter venoso subclavio derecho con extremo distal en vena cava superior. No se identifica linfonodos mediastínicos mayores a 10 mm. Escaso enfisema de partes blandas en pared torácica izquierda. Esófago con sonda enteral avanzada a estómago.
IMPRESIÓN DIAGNÓSTICA: Derrame pleural de moderada cuantía bilateral. Enfisema pulmonar. Pequeño nódulo pulmonar del lóbulo medio, de naturaleza indeterminada. Ateromatosis cálcica aórtica.